Informe de TC de tórax

Hallazgos:
Árbol traqueo-bronquial principal permeable. No se observa imágenes de condensación ni nódulos sospechosos. No se observan nódulos pulmonares mayores de 4 mm. Tenues opacidades en vidrio esmerilado centrolobulillares, la mayores nodulares en el LII, en menor medida en LSD. Múltiples calcificaciones de hasta 3 mm, de distribución aleatoria, benignas. Mínimo enfisema centrolobulillar. Superficies pleurales y pericardio sin alteraciones. Corazón de tamaño normal. Dilatación del tronco de la arteria pulmonar, mide 32 mm. Dilatación de la porción ascendente de la aorta, mide 43 mm. Resto de los grandes vasos mediastínicos de trayecto y calibre normal. Ateromatosis aortocoronaria. No se observan linfonodos mediastínicos aumentados de tamaño. Nódulo tiroideo derecho hipodenso de 9 mm. Pequeña hernia hiatal con ascenso de la unión gastroesofágica y tejido adiposo al tórax. Espondilosis dorsal. No se observa lesiones traumáticas ni infiltrativas evidentes.

Impresión diagnóstica:
Opacidades en vidrio esmerilado de predominio lóbulo inferior izquierdo, probablemente secundario a proceso inflamatorio en remisión. Dilatación de la aorta ascendente y del tronco de la arteria pulmonar. Hernia hiatal. Nódulo tiroideo derecho. Ateromatosis aortocoronaria.